Informe de TC de tórax

Hallazgos:
Vía aérea principal permeable. No se observa focos de condensación ni nódulos pulmonares sospechosos. Compromiso intersticial pulmonar bilateral caracterizado por opacidades reticulares de distribución periférica, asociadas a engrosamiento septal y tenue vidrio esmerilado. No se observa panalización. Leve derrame pleural izquierdo. Superficies pleurales lisas. Grandes vasos mediastínicos permeables y de calibre conservado. Placas de ateroma parietales hipodensas aórticas. Corazón de tamaño normal. No se observa adenopatías mediastínicas. Linfonodo hiliar izquierdo de 8 mm, inespecífico. Pequeña hernia hiatal por deslizamiento. Adyacente a la hernia se observa imagen nodular de 24 mm de baja densidad, que impresiona corresponder a ascitis. Esqueleto torácico sin lesiones destructivas. Ascitis severa.

Impresión diagnóstica:
Enfermedad pulmonar difusa con algunos elementos de fibrosis, con patrón de posible UIP. Leve derrame pleural izquierdo. Ateromatosis aórtica. Pequeña hernia hiatal.